TC de tórax
Hallazgos: Vía aérea principal permeable. No se observa focos de condensación. Se ha resuelto el vidrio esmerilado bibasal. Persisten pequeños nódulos pulmonares de hasta 4 mm, sin cambios. No han aparecido otros nódulos. Grandes vasos mediastínicos permeables. Falta de representación de la vena yugular interna derecha, de trombosis crónica. Corazón de tamaño normal. Reservorio de quimioterapia subcutáneo pectoral izquierdo, con extremo de catéter en vena cava superior. No es visible la imagen sugerente de trombo asociada al catéter descrita en examen previo. Corazón de tamaño normal, no se observa derrame pericárdico. Linfonodos mediastínicos normales. No se observa derrame pleural. No se observa lesiones óseas de aspecto agresivo.
Impresión diagnóstica: Muy pequeños nódulos pulmonares bilaterales, estables.